TC de tórax
Hallazgos: Vía aérea principal permeable. Leve engrosamiento bronquial. Pequeña atelectasia posterior izquierda. Se ha resuelto los nódulos pulmonares basales que se observaban en tomografía de septiembre de 2018. Persiste un nódulo en el lóbulo inferior izquierdo de 4 mm. Leve engrosamiento septal periférico en el segmento basal posterior y basal lateral izquierdo. Pleural normal. Corazón de tamaño normal. Grandes vasos mediastínicos permeables, de calibre normal. El tronco de la arteria pulmonar mide 22 mm. Adenopatía axilar izquierda de 13 mm y aortopulmonar de 11 mm. Lesión lítica del cuerpo vertebral de T2 con esclerosis adyacente.
Impresión: Sin hallazgos sugerentes de un compromiso infeccioso en el tórax. Resolución de nódulos pulmonares basales. Leve engrosamiento septal basal izquierdo no específico, que podría corresponder a un compromiso intersticial secundario inicial. Adenopatías mediastínica y axilar izquierda. Lesión lítica de T12 con sígnos reparativos.